INFORME DE TC DE TÓRAX

HALLAZGOS:
Traquea y bronquios principales permeables, de calibre normal. Parénquima pulmonar de estructura normal, sin focos de condensación. No se observa derrame pleural. Grandes vasos de trayecto y calibre normal. . Corazón de tamaño normal. Pericardio sin alteraciones. Linfonodo hiliar derecho discretamente aumentado de tamaño (11 mm) Pequeña hernia diafragmatica posterior izquierda con contenido adiposo (que posiblemente corresponde a la imagen sugerente de derrame pleural en la radiografia).